Tomografía computada de tórax
Hallazgos: Vía aérea principal permeable. No se observa focos de condensación. Atelectasia parcial del lóbulo inferior izquierdo y atelectasias en banda en el lóbulo inferior derecho y en la língula. Trazas de enfisema pulmonar centroacinar. Leve derrame pleural izquierdo. Grandes vasos mediastínicos permeables y de calibre conservado, troncos supraaórticos elongados. Corazón de tamaño normal, con calcificaciones en el trayecto de las arterias coronarias. No se observa derrame pericárdico ni adenopatías mediastínicas. Esqueleto torácico sin lesiones de carácter agresivo.
Impresión diagnóstica: Derrame pleural leve izquierdo. Atelectasias bibasales. Ateromatosis coronaria.